Hallazgos:
Vía aérea principal permeable, con tubo traqueal a 26 mm de la carina. Algunos bronquios subsegmentarios del lóbulo superior izquierdo con contenido hipodenso. Resolución casi completa de la atelectasia del lóbulo inferior derecho. Cambios post-quirúrgicos en el lóbulo superior derecho. Extenso enfisema pulmonar. Derrame pleural derecho de significativa menor magnitud respecto a examen previo. El lóculo de la región superior, en relación con resecciones costales es de leve menor cuantía persistiendo algunas burbujas de gas y extensión a las partes blandas de la región axilar. Neumotórax laminar anterior derecho. Derrame pleural izquierdo leve, de leve mayor magnitud, con componente intracisural. No se observa derrame pericárdico. Corazón de tamaño normal. Ateromatosis cálcica coronaria. Grandes vasos mediastínicos de calibre y trayecto normales. Ateromatosis cálcica de aorta y vasos supraaórticos. No se observa adenopatías mediastínicas. Resección de 2do a 4to arcos costales anteriores derechos. Fractura del arco costal anterior de la quinta y sexta costillas derechas y arco posterior de la octava costilla derecha y pequeñas fracturas de arcos costales anteriores de la tercera a la sexta costillas izquierdas. Calcificaciones mamarias izquierdas. Sonda enteral con extremo distal en estomago. Catéter subclavio derecho con extremo distal en aurícula derecha. Tubo pleural derecho con extremo en la región posterosuperior del espacio pleural. Catéteres tipo pigtail en el espacio pleural derecho anterior del lóbulo medio y basal posterior. Resolución casi completa del enfisema de partes blandas de la región cervical y pared torácica. Leve cantidad de líquido libre peritoneal perihepático.

Impresión:
Derrame pleural derecho de significativa menor cuantía. Derrame pleural izquierdo leve, de mayor cantidad. Reexpansión del lóbulo inferior derecho. Resto sin variaciones significativas.